TC de tórax

Hallazgos:
Tráquea y árbol bronquial principal permeables. Pequeño divertículo traqueal derecho. Cambios postquirúrgicos en el pulmón derecho. Las nódulos descritos en el segmento basal lateral del lóbulo inferior derecho se mantienen sin cambios respecto a estudio previo (imagen 175 y 192). Otro pequeño nódulo en el lóbulo medio, de 2 mm (imagen 154), sin cambios respecto a estudio previo. Han disminuido los micronódulos del segmento lingular inferior, no se observan imágenes con morfología de de árbol en brote. Han desaparecido las opacidades en vidrio esmerilado del lóbulo inferior izquierdo. Derrame pleural laminar derecho, sin cambios. Corazón de tamaño normal. Pericardio sin alteraciones. Grandes vasos mediastínicos de trayecto y calibre normal. El tronco de la arteria pulmonar mide 22 mm. Ateromatosis calcificada del arco aórtico y vasos supraaórticos. Catéter de quimioterapia con extremo distal en vena cava superior. No se observan linfonodos mediastínicos aumentados de tamaño. Múltiples linfonodos axilares y en la pared anterior del tórax de forma bilateral. Leve engrosamiento parietal esofágico. Nódulos tiroideos. Secuela de fractura costal derecha. Espondilosis dorsal. No se observan lesiones óseas de aspecto agresivo.

Impresión:
Control de nódulos pulmonares, sin cambios respecto a estudio previo. Cambios postquirúrgicos del pulmón derecho. Derrame pleural laminar derecho de aspecto residual. Ateromatosis aórtica.